TC de tórax

Descripción de hallazgos:
Árbol traqueo bronquial de calibre conservado, permeable. Vasos supraaórticos de configuración habitual, se observa ateromatosis a nivel del tronco braquiocefálico y arteria subclavia izquierda, aorta a nivel del cayado,. La aorta descendente presenta abundantes placas de ateroma calcificadas, con un calibre conservado. La aorta ascendente no presenta placas. Arteria pulmonar de calibre normal. Corazón de tamaño normal, presenta múltiples calcificaciones en territorio de arterias coronarias, principalmente en el tronco de la aorta descendente anterior y de arterias circunflejas, también se observa calcificación del anillo aórtico. Hernia hiatal, con contenido gástrico. No se identifican linfonodos mediastínicos aumentados de tamaño. Los pulmones se observan bien expandidos, no se identifican nódulos en el espesor de su parénquima, presenta algunas tenues imágenes lineales bibasales que pudieran corresponder a fenómenos hipoventilatorios.

Impresión:
Signos de extensa ateromatosa aórtica con compromiso de arterias coronarias. Hernia hiatal con contenido gástrico.